INFORME DE TC DE TÓRAX

HALLAZGOS:
Múltiples nódulos pulmonares bilaterales de distribución al azar, no presentan variaciones de tamaño de más de 1 mm. No han aparecido nuevos nódulos. Escaso enfisema paraseptal. Árbol traqueo-bronquial principal permeable. Superficies pleurales y pericardio sin alteraciones. Corazón de tamaño normal. Ateromatosis de arterias coronarias. Grandes vasos mediastínicos de trayecto y calibre normales. No se observa linfonodos mediastínicos aumentados de tamaño. Foco esclerótico en el arco anterior del quinto arco costal derecho, sin cambios. Reservorio de quimioterapia en región superior del hemitorax derecho con extremo distal en vena cava superior.

IMPRESIÓN DIAGNÓSTICA:
Nódulos pulmonares bilaterales sin cambios significativos. Enfisema pulmonar leve. Ateromatosis coronaria.